Tomografía computada de tórax
Hallazgos: Árbol traqueo bronquial principal permeable. Dos nódulos pulmonares sólidos, uno de 20 x 15 mm de bordes espiculados en el segmento lateral del lóbulo medio (imagen 164) y otro de 13 mm en el segmento apicoposterior del lóbulo superior izquierdo (imagen 54) ambos que aumentado de tamaño respecto a examen previo. Nódulos sólidos de 3 mm en el segmento lateral del lóbulo medio (imagen158), otros nódulos sólidos de 4 y 5 mm en el segmento apico-posterior del lóbulos superior izquierdo, todos sin cambios respecto a estudio previo. Enfisema centrolobulillar confluente y paraseptal sustancial bilateral. Macroquistes y panal subpleural en la língula y lóbulo inferior izquierdo asociado a bronquiolectasias por tracción. Superficies pleurales y pericardio sin alteraciones. Ascenso del hemidiafragma izquierdo. Corazón de tamaño normal. Ateromatosis aortica, coronaria y vasos supraaórticos. Adenopatía de 16 mm paratraqueal inferior derecha, que previamente medía 11 mm. Espondilosis dorsal, lesiones y erosivas de márgenes escleróticos en las plataformas vertebrales de cuerpos vertebrales de L1 y L2, probablemente reflejando cambios degenerativos. Costillas cervicales bilaterales fusionadas con los primeros arcos costales. Reservorio de quimioterapia en la zona pectoral derecha con catéter venoso central en vena cava superior.
Impresión: Nódulos pulmonares de lóbulos superiores, de significativo mayor tamaño que en examen previo. Resto de los nódulos pulmonares se han mantenido estables. Enfisema pulmonar moderado-severo y signos de fibrosis pulmonar. Adenopatía paratraqueal derecha, de mayor tamaño. Ateromatosis aórtico-coronaria.